TC de tórax
Hallazgos: Árbol traqueo-bronquial principal permeable. No se identifican focos de condensación. Persiste el extenso engrosamiento septal liso bilateral y del intersticio axial, asociado a opacidades parcheadas en vidrio esmerilado de aspecto congestivo. Leve derrame pleural bilateral, de discreta mayor cuantía. No se observa neumotórax. Corazón con dilatación de la aurícula izquierda sin variación. No se observa derrame pericárdico. Ateromatosis aortocoronaria y signos de revascularización miocárdica sin variación. Alambres de esternotomía continuos. Esqueleto torácico sin otras lesiones óseas traumáticas ni de aspecto agresivo. Daño hepático crónico asociado a esplenomegalia y ascitis perihepática de leve menor cuantía.
Impresión: Examen sin hallazgos sugerentes de neumonía por COVID-19. Signos de edema pulmonar. Leve derrame pleural bilateral, de discreta mayor cuantía. Dilatación de aurícula izquierda. Ateromatosis aortocoronaria. Daño hepático crónico con signos de hipertensión portal caracterizados por esplenomegalia y leve ascitis perihepática.